Informe de TC de tórax

Descripción de hallazgos:
Grandes vasos mediastínicos de trayecto y calibre normal. Corazón de tamaño normal. Árbol tráqueo-bronquial principal permeable. Pulmones bien insuflados, sin imágenes de condensación. Persiste el nódulo mixto (componente sólido y en vidrio esmerilado), de bordes irregulares, con broncograma aéreo, de 19 mm de diámetro mayor en segmento basal anterior del lóbulo inferior derecho. Bandas atelectásicas en segmento anterior de ambos lóbulos superiores, segmento lateral del lóbulo medio, segmento lingular, segmentos basales del lóbulo inferior izquierdo. Nódulo sólido de 8 mm en segmento basal lateral del lóbulo inferior izquierdo. Pequeños nódulos pulmonares calcificados a derecha. No se observa derrame pleural. Se identifican los siguientes linfonodos en mediastino: Ubicación Número Diámetro menor Paratraqueales superiores derechos 2 5 y 7 mm Paratraqueales inferiores derechos 2 4 y 5 mm Subcarinales 1 5 mm Aorto pulmonar 1 4 mm

Impresión:
Nódulo de aspecto maligno en segmento basal anterior del lóbulo inferior derecho. Restantes nódulos pulmonares de naturaleza indeterminada.